INFORME DE TC DE TÓRAX

HALLAZGOS:
Tráquea y bronquios principales permeables. No se identifican imágenes de condensación. Pequeño broncocele en el segmento basal anterior del lóbulo inferior derecho (imagen 201) y segmento apical del lobulo superior derecho (imagen 66.imagen 117), con calcificaciones periféricas. Nódulo benigno calcificado en base pulmonar izquierda. Nódulo subpleural de 6 mm en segmento basal anterolateral del lóbulo inferior izquierdo (imagen 170), posiblemente linfonodo intrapulmonar. Pequeñas opacidades centrolobulillares, algunas imágenes de impactación mucosa distal y calcificaciones en lóbulo superior derecho. Superficie pleural y pericardio sin alteraciones. Grandes vasos mediastínicos de calibre conservado. Placas calcificadas aórticas en porción sinusal, arco y aorta descendente y en tronco braquiocefálico izquierdo. Corazón de tamaño conservado. No se observan linfonodos mediastínicos son aumentado de tamaño. Pequeña hernia hiatal por deslizamiento. Hipercifosis dorsal, con aumento del diámetro anteroposterior del tórax. Fracturas por hundimiento de la plataforma superior de los cuerpos vertebrales de T12 y L2. Esqueleto torácico sin lesiones de aspecto infiltrativo evidentes.

IMPRESIÓN DIAGNÓSTICA:
Nódulo subpleural basal izquierdo, sugerente de linfonodo intrapulmonar. Patologia de la vía aérea, caracterizada por pequeños broncoceles e imagenes de impactación mucosa. Ateromatosis aórtica y de vasos supraaórticos. Pequeña hernia hiatal.